TC de tórax

Hallazgos:
Se logra adecuado contraste a nivel de arteria pulmonar y sus ramas segmentarias. No se identifican defectos de llene endoluminales compatibles con trombos. Arteria pulmonar de calibre normal, mide hasta 27 mm de diámetro máximo. La relación ventrículo derecho - ventrículo izquierdo es menor a 1 y no se observa desviación del tabique interventricular hacia la izquierda. Aorta torácica y troncos arteriales supra aorticos de calibre normales y permeables. No se observan flap de disección. Corazón de tamaño normal, sin derrame pericardico. Árbol tráqueo-bronquial principal de calibre normal y permeable. Pulmones bien insuflados, sin condensación. No hay derrame pleural ni neumotórax. No se observa linfonodos mediastínicos mayores a 10 mm.

Impresión diagnóstica:
Examen negativo para un síndrome aórtico agudo y tromboembolismo pulmonar actual.